TC de tórax

Descripción de hallazgos:
Árbol traqueo bronquial principal permeable. No se observa imágenes de condensación. Pequeño nódulo pulmonar completamente calcificado en el segmento lingular superior del lóbulo superior izquierdo, mide 3 mm (Imagen 103), benigno. No se observa nódulos pulmonares mayores de 4 mm. Superficies pleurales y pericardio, sin alteraciones. No se observa derrame pleural. Corazón de tamaño normal. Grandes vasos mediastínicos de trayecto y calibre conservados. No se observa linfonodos mediastínicos, axiales ni supraclaviculares aumentados de tamaño. Esqueleto torácico sin lesiones óseas traumáticas ni destructivas evidentes. Reservorio de quimioterapia subcutáneo en región pectoral derecha, con extremo distal en aurícula derecha.

Impresión diagnóstica:
Examen sin evidencia de diseminación secundaria torácica.